Informe de TC de tórax

Descripción de hallazgos:
Arbol traqueo-bronquial principal permeable. Pulmones adecuadamente insuflados, no se observan imágenes de condensación ni nódulos. Superficies pleurales y pericardio sin alteraciones. Corazón de tamaño normal. Grandes vasos mediastínicos de calibre y trayecto normales. No se observan linfonodos aumentados de tamaño. Prótesis mamarias. Esqueleto torácico sin lesiones traumáticas ni destructivas.

Impresión:
Examen sin hallazgos de significado patológico.